INFORME DE TC DE TÓRAX

DESCRIPCIÓN DE HALLAZGOS:
Contraste adecuado de la arteria pulmonar y sus ramas principales, no se observaron defectos de llenado que sugieran trombos. Tronco arterial pulmonar de calibre normal. Corazón con discreta dilatación de la aurícula izquierda. Calcificaciones en arterias coronarias. No se observa derrame pericárdico. Tampoco se identifica derrame pleural. Adenopatías cervical baja izquierda y subcarinales de hasta 12 mm. Vía aérea principal permeable. Ha aumentado la extensión del compromiso pulmonar respecto a tomografía previa, actualmente predomina la condensación y el empedrado tanto peribroncovascular como periférico, dado por múltiples focos pequeños confluentes. Sin lesiones óseas de carácter agresivo. Calcificaciones en ambos senos renales, sin hidronefrosis. Algunos divertículos en las porciones visibles del colon, sin signos de complicación.

IMPRESIÓN:
Sin evidencias de tromboembolismo pulmonar. Aumento del compromiso pulmonar multifocal conocido. Ateromatosis coronaria. Pequeñas adenopatías cervical baja izquierda y subcarinales.